Informe de TC de tórax

Descripción de hallazgos:
Examen técnicamente adecuado, con buena opacificación de la arteria pulmonar y sus ramas. No se observan defectos de llene en el árbol arterial pulmonar compatibles con trombos. Tronco de la arteria pulmonar de 38 mm de diámetro. Relación VD/VI < 1. Grandes vasos mediastínicos sin alteraciones. Ateromatosis cálcica de aorta toráxica y arterias coronarias. Aumento de tamaño de linfonodos paratraqueales derecho, de hasta 17 mm. Árbol traqueo-bronquial principal permeable. Pulmones poco insuflados. En el segmento apical del LSD, se identifica un nódulo sólido de 21 mm, de bordes espiculados. Leve a moderado enfisema centrolobulillar y paraseptal. Leve a moderado derrame pleural derecho, asociado a un foco de condensación basal de aspecto atelectásico. Corazón aumentado de tamaño. Cambios postquirúgicos en esternón, con suturas metálicas continuas. Incidentalmente el hígado se observa de bordes irregulares, con aumento relativo del lóbulo caudado Fractura flexocompresiva de L1, sin aparente compromiso del muro posterior.

Impresión:
Examen sin evidencias de tromboembolismo pulmonar. Nódulo de aspecto neoplásico en el segmento apical de lóbulo superior derecho. Adenopatías paratraqueales. Dilatación del tronco de la arteria pulmonar que impresiona en el contexto de hipertensión pulmonar. Leve a moderado derrame pleural derecho, asociado a un foco de condensación basal de aspecto atelectásico. Leve a moderado enfisema centrolobulillar y paraseptal. Cardiomegalia. Signos de daño hepático crónico. Fractura flexocompresiva de L1.